Tomografía computada de tórax

Descripción de hallazgos:
Tráquea y bronquios principales permeables. Enfisema centro lobulillar y paraseptal mayor en las regiones superiores de ambos pulmones. Tres nódulos pulmonares en el lóbulo superior derecho de 5 y 4 mm. de diámetro. Nódulo de 3 mm. en el lóbulo medio. Opacidad nodular plana de 1.6 cm. en el segmento posterior del lóbulo inferior derecho. Opacidad nodular en el segmento antero-medial del lóbulo inferior izquierdo de 4 mm. Tenues opacidades en vidrio esmerilado en el segmento anterior del lóbulo superior izquierdo. Leve derrame pleural bilateral con condensación sublpleural en el lóbulo inferior izquierdo. Grandes vasos de calibre y configuración normal. Ateromatosis aórtica y de arterias coronarias. No se observan linfonodos hiliares o mediastínicos aumentados de tamaño. Pequeña hernia hiatal por deslizamiento.

Impresión:
Derrame pleural bilateral asociado a condensación basal izquierda de aspecto atelectásico. Nódulos y opacidades nodulares bilaterales de aspecto tomográfico indeterminado. Enfisema pulmonar. Ateromatosis aórtica y de arterias coronarias.